HALLAZGOS:
Árbol tráqueo-bronquial principal permeable. Grandes vasos mediastínicos de trayecto y calibre normal. Volumen pulmonar conservado. Múltiples focos de consolidación bilaterales, con distribución predominantemente subpleural, rodeados de áreas de atenuación en vidrio esmerilado. Nódulos pulmonares bilaterales de hasta 6 mm, algunos calcificados. No se observa derrame pleural. No se observa linfonodos mediastínicos aumentados de tamaño. Algunos linfonodos mediastínicos e hiliares derechos calcificados. Corazón de tamaño normal. Ateromatosis cálcica de la aorta.

IMPRESIÓN:
Enfermedad pulmonar multifocal. Entre los diagnósticos diferenciales considerar neumonia organizada versus neoplasia. Ateromatosis aórtica.